Tomografía computada de tórax
Descripción de hallazgos: Se realiza adquisición helicoidal desde los ápices a las bases pulmonares. Se obtiene adecuada opacificación de arteria pulmonar y sus ramas hasta el nivel subsegmentario. No identifico defectos de llene sugerentes de trombo embolismo pulmonar. Corazón aumentado de tamaño en forma global. Imagen alargada hipodensa no captante del medio de contraste, de 11 X 35 mm, compatible con trombo a nivel de la aurícula derecha, en relación a extremo distal de catéter. No se observa desplazamiento del septo interventricular. La relación VD/VI es igual a 1. No se identifica derrame pericárdico. Se identifica calcificación difusa y engrosamiento del pericardio. No observo linfonodos mediastínicos mayores de 10 mm. Aorta y troncos supraaórticos principales de calibre conservado. Árbol traqueo bronquial principal permeable. Tubo orotraqueal normosituado, con extremo distal a 4.2 cm de la carina. Condensación con disminución de volumen a nivel del lóbulo medio derecho, segmento basal anterior, basal lateral y basal posterior del lóbulo inferior derecho. Bandas atelectásicas basales a izquierda. Se identifica leve derrame pleural derecho, con captación de la pleura parietal y visceral. No se identifica neumotórax. En los cortes altos del abdomen se identifica leve cantidad de líquido libre peritoneal. Pequeña hernia hiatal, sin signos de complicación actual. El examen con ventana ósea no evidencia hallazgos relevantes que consignar. Vía venosa subclavia derecha y catéter subclavio izquierdo, ambos con extremo distal insinuados en aurícula derecha. Sonda nasoenteral con extremo distal en estómago.
Impresión: Trombo a nivel intra auricular derecho, en contacto a punta de catéter, sin evidencias de tromboembolismo pulmonar. Condensación atelectásica del lóbulo medio y parcialmente del lóbulo inferior a derecha. Derrame pleural organizado a derecha. Bandas atelectásicas basales a izquierda. Calcificaciones pericárdicas y leve ascitis, con aspecto de pericarditis constrictiva. Pequeña hernia hiatal.